TC de tórax
Hallazgos: Tráquea y bronquios permeables, de calibre conservado. Enfisema pulmonar de predominio centrolobulillar, mayor en los lóbulos superiores. No se observan focos de condensación ni nódulos sospechosos. No se observa derrame pleural. Grandes vasos del mediastino de trayecto y calibre conservado. Placas de calcio en la pared aórtica. Corazón de tamaño normal. Pericardio sin alteraciones. Linfonodos hiliares y mediastínicos de tamaño conservado. Clips quirúrgicos de gastrectomía total con anastomosis en el esófago distal. No se observan adenopatías supraclaviculares o axilares. No se observan lesiones óseas destructivas.
Impresión: Examen sin hallazgos sugerentes de diseminación secundaria en el tórax. Enfisema pulmonar. Ateroesclerosis aórtica.